Tomografía computada de tórax

Hallazgos:
Árbol traqueo-bronquial principal permeable. Extenso compromiso pulmonar bilateral tanto periférico como peribroncovascular, caracterizado por vidrio esmerilado y condensación, el vidrio esmerilado predomina en regiones anteriores y superiores y las condensaciones hacia posterior y las bases. Superficies pleurales y pericardio sin alteraciones. Corazón de tamaño normal. Grandes vasos mediastínicos de trayecto y calibre normales. Adenopatía paratraqueal superior derecha de 12 mm. Esqueleto torácico sin lesiones de aspecto agresivo.

Impresión diagnóstica:
Extenso neumopatía multifocal con patrón altamente sugerente de COVID-19. Adenopatía mediastínica inespecífica.